Informe de TC de tórax
Hallazgos: Tráquea y bronquios principales permeables. En el parénquima pulmonar persiste un nódulo de 5,4 mm presente en el lóbulo medio, en el límite entre el segmento lateral y medial, el cual no ha variado respecto al examen previo. No se observan nuevos nódulos pulmonares, áreas de condensación ni signos de compromiso intersticial. No hay derrame pleural. Estructuras vasculares mediastínicas de calibre normal. Corazón de tamaño normal, no hay alteraciones pericárdicas.
Impresión: Nódulo pulmonar de aspecto tomográfico indeterminado, estable respecto a tomografía computada previa.